Tomografía computada de tórax
Descripción de hallazgos: Tráquea y bronquios principales permeables. No se observan focos de condensación ni nódulos sospechosos. Nódulos en vidrio esmerilado centrolobulillares de predominio en lóbulos superiores. Atelectasia parcial de la língula y subsegmentarias de los restantes lóbulos, destacando una nueva anterior del LSD. Superficies pleurales sin alteraciones. Corazón de tamaño normal. Leve derrame pericárdico. Finas calcificaciones en el plano de la válvula aórtica. Grandes vasos mediastínicos de trayecto y calibre conservado. Pequeñas placas de ateroma calcificadas en el arco aórtico. No se observan linfonodos mediastínicos aumentados de tamaño. Linfonodo prominente de 6 mm epipericárdico derecho. Marcapasos en región prepectoral izquierda, con extremos distales de electrodos en orejuela y ventrículo derechos. Tiroides prominente, con nódulo derecho de 7 mm aprox con pequeña calcificación excéntrica. Esqueleto tóracico sin lesiones de aspecto agresivo. Leves cambios degenerativos multisegmentarios de la columna dorsolumbar. En cortes superiores de abdomen se observa múltiples lesiones focales hepáticas hipodensas, bien definidas, algunas de las cuales han aumentado de tamaño con respecto a estudio previo, en particular la mayor tamaño en lóbulo hepático derecho mide 39 mm (anterior de 16 mm).
Impresión: Signos de bronquiolitis respiratoria asociada al hábito tabáquico. Atelectasia parcial de la língula y subsegmentarias bilaterales. Leve derrame pericárdico. Pequeño nódulo tiroideo derecho parcialmente calcificado. Ateromatosis aórtica. Lesiones focales hepáticas, algunas de mayor tamaño respecto a estudio previo. Se sugiere estudio dirigido.